Hallazgos:
Árbol traqueobronquial principal permeable. No se observan imágenes de condensación. Nódulo de 4 mm en el segmento superior del LII (imagen 85) y pequeño nódulo de 3 mm en el segmento posterior del LSD (imagen 40). Bandas atelectásicas en LM, língula y lóbulos inferiores. No se observa derrame pleural. Pericardio sin alteraciones. Corazón de tamaño normal. Grandes vasos mediastínicos de calibre y trayecto normal. Pequeñas placas calcificadas de pared aórtica. No se observan linfonodos aumentados de tamaño en el mediastino. Esqueleto torácico sin lesiones destructivas.

Impresión diagnóstica:
Nodulo pulmonar del LII sin cambios significativos. Aparición de pequeño nodulo en el lóbulo superior derecho.